TOMOGRAFÍA COMPUTADA DE TÓRAX
HALLAZGOS: Árbol traqueo bronquial principal permeable. Bronquio segmentario basal posterior derecho con lumen ocupado por material hipodenso sugerente de corresponder a secreciones. En el parénquima pulmonar hay fenómenos atelectásico en la región dependiente del lóbulo inferiore derecho y una banda atelectásica en el segmentos anterior del lóbulo superior izquierdo. No observo nódulos ni masas pulmonares. No observo derrame pleural. En el mediastino no observo adenopatías. Aorta de calibre normal, con extensa ateromatosis calcificada del arco y las arterias coronarias. By pass aorto coronarios y mamario interno izquierdo. Aumento de calibre de la arteria pulmonar hasta 3.2 cm, no observo defectos de llene. Cerclaje de alambre esternal.
IMPRESIÓN DIAGNÓSTICA: No observo evidencias de adenopatías mediastínicas. Fenómeno atelectásico en parénquima pulmonar bibasales. Cardiopatía coronaria operada. Hallazgos sugerentes de hipertensión pulmonar.